Tomografía computada de tórax

Descripción de hallazgos:
Engrosamiento parietal asimétrico hiperdenso en fase sin contraste que compromete aorta ascendente, arco y origen de troncos supraaórticos, especialmente tronco arterial braquiocefálico y arteria subclavia derecha, compatible hematoma intramural, con espesor de 8 mm aprox. Se observa inmediatamente distal a la emergencia de la arteria coronaria izquierda una solución de la continuidad intimal del seno de valsalva izquierdo, que determina un flap de disección, con extensión de 25 mm. Arterias coronarias permeables en sermentos proximales, ectasia de tercio proximal de la circunfleja. A partir del istmo aortico hay flujo en el espesor del hematoma mural, constituyendo progresivamente un falso lumen (disección clasica), que compromete hasta la unión toracoabdominal. Las medidas de la aorta son: · Anillo valvular aórtico: 24 mm. · Porción sinusal: 42 mm. · Unión sino-tubular: 34 mm. · Aorta ascendente y proximal: 36 mm. · Arco aórtico distal: 42 mm. · Aorta descendente: 40 mm. Dilatación del tronco de la arteria pulmonar, que mide 42 mm de diámetro. Corazón aumentado de tamaño. Adenopatías paratraqueales inferiores bilaterales y preaórticas de hasta 11 mm. Árbol traqueo-bronquial principal permeable. Pulmones regularmente insuflados. Opacidad lineal subpleural en el segmento apical del lóbulo superior derecho, probablemente cicatricial. Opacidades reticulares subpleurales en las porciones declives de los lóbulos inferiores posiblemente por hipoventilación. Tenue enfisema paraseptal de predominio en lóbulos superiores. Leve derrame pleural bilateral de baja densidad, mayor a izquierda, asociada a atelectasia pasiva parcial de los lóbulos inferiores. Esqueleto torácico sin alteraciones.

Impresión:
Hematoma intramural tipo A de la aorta, asociado a flap de disección en seno de valsalva izquierdo y disección clásica de aorta descendente torácica. Signos de hipertensión pulmonar. Derrame pleural bilateral mayor a izquierda asociado a atelectasia pasiva parcial de los lóbulos inferiores. Cardiomegalia.